TC de tórax
Hallazgos: Cateter de quimioterapia con su extremo distal en vena cava superior. Se compara con primera tomografía computada de noviembre del 2010. Varios de los nódulos pulmonares visibles en ese examen han desaparecido y los restantes han disminuido significativamente de tamaño. No han aparecido otros nódulos pulmonares. No se observa linfonodos mediastínicos aumentados de tamaño. Las estructuras vasculares mediastinicas no presentan alteraciones. Cámaras cardiacas de tamaño normal